HALLAZGOS: Árbol traqueo-bronquial principal permeable. No se observan focos de condensación. Nódulo sólido del segmento anterior del lóbulo superior izquierdo, de bordes bien definidos, mide 14x11 mm, lo que representa un volumen de 0,98 ml (variación menor de 20%, no significativa respecto a estudios anteriores). Corazón de tamaño normal. Grandes vasos mediastínicos permeables y de calibre normal. Leve ateromatosis calcificada aortocoronaria. No se observan linfonodos mediastínicos mayores de 10 mm Esqueleto torácico sin lesiones de aspecto agresivo.
IMPRESIÓN: Nódulo sólido pulmonar izquierdo conocido, sin cambios significativos. Resto de estudio sin variaciones que consignar.